Descripción de hallazgos:
Examen limitado por adquisición en espiración. Vía aérea principal permeable. Traqueostomía, bien posicionada. No se observa focos de condensación ni nódulos pulmonares sospechosos. Algunas opacidades en vidrio esmerilado bibasales, de aspecto hipoventilatorio. Atelectasias subsegmentarias en lóbulos inferiores, mayor a izquierda. No se observa derrame pleural. Imagen hipodensa en las ramas arteriales pulmonares para los segmentos apical y posterior del lóbulo superior derecho compatibles con trombos, en este estudio no angiográfico. Restantes vasos mediastínicos permeables. Placas de ateroma calcificadas parietales aórticas. Corazón de tamaño conservado. Calcificaciones coronarias. No se observa derrame pericárdico. Linfonodos mediastínicos de tamaño normal. Pequeña hernia hiatal por deslizamiento. Sonda enteral avanzada a abdomen. En la región cervical inferior izquierda se observa parcialmente una masa sólida con áreas quísticas y una fina calcificación periférica, que mide 33 mm en su eje mayor en el plano axial. Mínimo enfisema de partes blandas cervical inferior. Esqueleto torácico sin lesiones destructivas.

Impresión:
Masa cervical inferior izquierda de aspecto neoplásico. Tromboembolismo pulmonar segmentario derecho. Ateromatosis aortocoronaria.